TC DE TÓRAX
HALLAZGOS: Tráquea y árbol bronquial principal permeable. Disminución de volumen de ambos lóbulos inferiores identificándose focos de relleno alveolar. Otros focos de relleno alveolar se observan en la língula. No se identifican adenopatías mediastínicas aumentadas de tamaño. Grandes vasos torácicos de calibre normal, identificándose algunas placas ateromatosas aórticas calcificadas. Imágenes semiluna en el la aorta descendente inmediatamente distal a la emergencia de la arteria subclavia izquierda con medialización de las placas ateromatosas calcificadas visibles que podría corresponder a un hematoma intramural antiguo. Corazón de tamaño normal, sin derrame pericárdico. No se observa derrame pleural ni neumotórax. Esqueleto torácico sin lesiones óseas destructivas.
IMPRESIÓN: Focos de condensación basales bilaterales y en língula sugerentes de proceso infeccioso inflamatorio en evolución con disminución de volumen de ambos lóbulos inferiores. Imágenes semiluna en la aorta descendente con medialización de placas ateromatosas calcificadas que impresiona corresponder a una hematoma intramural antiguo.